Informe de TC de tórax

Descripción de hallazgos:
Tráquea y bronquios principales permeables y de calibre conservado. Moderado enfisema pulmonar centrolobulillar mayor en las regiones superiores de ambos pulmones. No se observa focos de condensación ni nódulos pulmonares. Superficies pleurales normales. Grandes vasos de configuración y calibre normal. La aorta ascendente mide 3,9 y la descendente 3,5 cm de diámetro mayor. Ateromatosis aórtica y de troncos supraaórticos con calcificaciones parietales en el origen de éstos. Ateromatosis de arterias coronarias. Ambas presentan un nacimiento normal en sus respectivos senos de valsalva. Corazón de tamaño normal. No se observa linfonodos hiliares o mediastínicos aumentados de tamaño.

Impresión:
Moderado enfisema pulmonar. Ateromatosis aórtica y de arterias coronarias.